Hallazgos: Árbol traqueo-bronquial principal permeable Nódulo subpleural de 5 mm ubicado en el segmento posterior de LII, compatible con linfonodo. Superficies pleurales y pericardio sin alteraciones. Lesión quística de 26 mm con densidad de líquido, homogénea, ubicada en el mediastino anterior, de leve mayor tamaño que en estudio del año 2007, medía 23 mm. Corazón de tamaño normal. Grandes vasos mediastínicos de trayecto y calibre normales. El tronco de la arteria pulmonar mide 23 mm. No se observan linfonodos mediastínicos aumentados de tamaño. Esqueleto torácico sin lesiones. Nódulo suprarrenal izquierdo de 12 mm, con densidad grasa compatible con adenoma. Nódulo tiroideo izquierdo de 13 mm.
Impresión diagnóstica: Sin hallazgos sugerentes de fibrosis. Lesión quística en mediastino anterior de aspecto no agresivo, de leve mayor tamaño que en el año 2007.